HALLAZGOS:
Arbol traqueo bronquial principal permeable. En el parénquima pulmonar no observo áreas de condensación. Muy tenues opacidades en vidrio esmerilado centro lobulillares en lóbulos superiores. No observo área de condensación ni lesiones cavitadas. En los segmentos basales posteriores de ambos lóbulos inferiores se ven bandas parenquimatosas de aspecto atelectásico, que hacia el segmento basal posterior bilateral adoptan una configuración nodular de base pleural, y son levemente hipodensos. No observo derrame pleural. Derrame pericardico laminar. Aorta y arteria pulmonar de calibre conservado, no hay adenopatías mediastínicas. Vía venosa subclavia izquierda con extremo distal en cava superior. Corazón de tamaño conservado, derrame pericárdico laminar.

IMPRESIÓN:
Muy tenues opacidades en vidrio esmerilado en lóbulos superiores. Opacidades atelectásicas bibasales, de configuración nodular plantea diagnóstico diferencial de infarto pulmonares, eventualmente complementar con angioTAC de tórax de estimarse clínicamente atingente.